Hallazgos: Árbol traqueo-bronquial principal permeable. Pulmones adecuadamente insuflados, sin imágenes de condensación, con pequeña banda atelectásica subsegmentaria lingular y nodulos solidos izquierdos de hasta 4mm sin cambios significativos respecto a estudio previo (imágenes 36, 46, 70, 81 y 87) Superficies pleurales y pericardio sin alteraciones. Corazón de tamaño normal. El tronco de la arteria pulmonar mide 32 mm. No se observan linfonodos mediastínicos aumentados de tamaño. Esqueleto torácico sin lesiones de aspecto agresivo.
Impresión diagnóstica: Nódulos pulmonares sin cambios significativos respecto a estudio previo. Signos de hipertensión pulmonar.